TC de tórax

Descripción de hallazgos:
Examen con artefactos de movimiento, lo que deteriora la calidad de la imagen. En estas condiciones impresiona arbol tráqueo-bronquial principal permeable. Pulmones bien insuflados, sin imágenes de condensación ni nódulos sospechosos. No se observa derrame pleural, como tampoco signos de neumotórax. Grandes vasos mediastínicos de trayecto y calibre normal. Linfonodos mediastínicos menores de 10 mm. Corazón de tamaño normal. Pequeño trayecto lineal que atraviesa la cortical lateral del extremo proximal de la clavícula derecha, sin edema de las partes blandas adyacentes ni colecciones circundantes.

Impresión:
Defecto lineal de la cortical del extremo proximal de la clavícula derecha, sin edema de las partes blandas circundantes, el que puede corresponder a canal vascular nutricio o pequeña fractura de rasgo incompleto. Resto del estudio sin hallazgos patológicos.